INFORME DE TC DE TÓRAX

HALLAZGOS:
Vía aérea central principal permeable. No identifico focos de condensación ni nódulos pulmonares de aspecto sospechoso. Superficies pleurales y pericardio sin alteraciones. Grandes vasos mediastínicos de calibre y trayectos normales. Corazón de tamaño normal. No se observan adenopatías mediastínicas. Esqueleto torácico sin lesiones agresivas evidentes.

IMPRESIÓN DIAGNÓSTICA:
Estudio sin evidencia de diseminación de neoplasia primaria conocida.